Tomografía computada de tórax
Antecedentes clínicos de flutter auricular. Insuficiencia cardíaca con fracción de eyección preservada. Hipertensión arterial pulmonar y dilatación del VD. Hallazgos. Se explora dirigidamente el territorio de la arteria pulmonar. Todos los vasos presentan calibre normal, sin defectos endoluminales sugerentes de tromboembolismo. Arteria pulmonar de 26 mm, de tamaño normal. Corazón levemente aumentado de tamaño. Dilatación ventricular derecha con cavidad de 57 mm. Dilatación biauricular, con áreas de 50 cm² el derecho y de 46 cm2 a izquierda. Tráquea y bronquios de calibre normal, permeables. Leve engrosamiento bronquial segmentario bilateral. No se identifican lesiones nodulares pulmonares ni áreas de condensación. El parénquima pulmonar es de arquitectura normal, la adquisición en espiración muestra atrapamiento aéreo de predominio basal. No hay evidencia derrame pleural ni pericárdico. Aorta de calibre y trayecto normales, con algunas placas de ateroma calcificadas en el cayado. Tronco vasculares supraaórticos calibres normales. No se identifican adenopatías en el mediastino. No se observan lesiones óseas destructivas. Fractura antigua consolidada en cuerpo esternal. Quistes corticales simples en ambos riñones.
Impresión: Examen sin evidencias de tromboembolismo pulmonar agudo ni crónico. Leve cardiomegalia con dilatación biauricular y ventricular derecha. Ateromatosis aortocoronaria. Discreto engrosamiento bronquial bilateral, asociado a atrapamiento aéreo, sugiere enfermedad de la vía aérea con patrón obliterativo.